Tomografía computada de tórax

Hallazgos:
Tráquea y bronquios principales permeables. Pequeño adosado de 4 mm en el segmento apico posterior del lóbulo superior izquierdo. No hay adenopatías mediastínicas. Corazón y vasos mediastínicos de calibre y trayecto normal. No hay derrame pleural ni pericárdico. No se demostró lesiones óseas. Tenues opacidades en vidrio esmerilado dependiente de los lóbulos inferiores, de aspecto hipoventilatorio.

Impresión:
Pequeño nódulo pulmonar sugerente de un linfonodo intrapulmonar.